Descripción de hallazgos:
Árbol traqueo-bronquial principal permeable. Imágenes nodulares parietales en tráquea superior y tabiques en la carina, que pueden corresponder a secreciones. No se observan focos de condensación. Tenues opacidades de atenuación en vidrio esmerilado bibasales y atelectasia subsegmentaria basal derecha. Superficies pleurales y pericardio sin alteraciones. Corazón de tamaño normal. Calcificaciones coronarias. Grandes vasos mediastínicos de trayecto y diámetro normales. Ateromatosis cálcica aórtica y de vasos supra aórticos. No se observan linfonodos mediastínicos aumentados de tamaño. Fracturas de aspecto antiguo del 10° a 12° arco costal posterior derecho.

Impresión:
Tenues opacidades en vidrio esmerilado bibasales. Pueden estar en contexto residual o por fenómenos de hipoinsuflación. Ateromatosis aorto-coronaria y de vasos supra aórticos. Fracturas costales antiguas derechas.